Tomografía computada de tórax

Hallazgos:
Árbol tráqueo-bronquial principal permeable. Grandes vasos mediastínicos de trayecto y calibre normal. Pulmones bien insuflados, sin sombras de condensación. Nódulo de 11 mm de diámetro en el segmento basal posterior del lobulo inferior izquierdo, con calcificación central. Nódulo de 4 mm de diámetro en el segmento superior del lobulo inferior izquierdo, calcificado. ni nódulos. Pequeña banda densa periférica de aspecto residual en el segmento lingular inferior. No se observa derrame pleural. No se observa linfonodos mediastínicos aumentados de tamaño. Corazón de tamaño normal.

Impresión:
Nódulos pulmonares de aspecto benigno.